Informe de TC de tórax

Hallazgos:
Se logra adecuado contraste a nivel de arteria pulmonar y ramas segmentarias. No se observan defectos de llene sugerentes de trombos. Arteria pulmonar a nivel de la bifurcación de calibre normal. Cámaras cardiacas de tamaño normal, sin desviación de septo y con relación VD/VI menor a 1. Árbol tráqueo-bronquial principal permeable. Grandes vasos mediastínicos de trayecto y calibre normal. Pulmones bien insuflados, con atelectasia basal izquierda. Nodulos sólidos en el lóbulo superior derecho sin cambios respecto a examen anterior. Derrame pleural izquierdo. No se observa linfonodos mediastínicos aumentados de tamaño.

Impresión:
Examen negativo para tromboembolismo pulmonar. Derrame pleural izquierdo asociado a atelectasia basal adyacente.